Tomografía computada de tórax

Hallazgos:
Nódulos pulmonares sin cambios al comparar con estudio previo. No han aparecido otros nódulos. No se observan focos de condensación. Superficies pleural normales, sin derrame. Grandes vasos de configuración y calibre normal. Ateromatosis aórtica. Corazón de tamaño normal. No se observa linfonodos hiliares o mediastínicos aumentados de tamaño.

Impresión:
Nódulos pulmonares estables al comparar con estudio previo.